Hallazgos:
Examen técnicamente adecuado, con buena opacificación de la arteria pulmonar y sus ramas. Se observa un defecto de llene central de una rama subsegmentaria de la arteria pulmonar derecha en el segmento lateral del lóbulo medio y anterior del lóbulo superior derecho. Tronco de la arteria pulmonar de 28 mm de diámetro. Cámaras cardiacas de tamaño conservado, con relación VD/VI < 1. Grandes vasos mediastínicos sin alteraciones. No se observan linfonodos mediastínicos aumentados de tamaño. Superficies pleurales y pericardio sin alteraciones. Árbol traqueo-bronquial principal permeable. Focos de condensación atelectásicos bibasales. Extenso vidrio esmerilado, asociado a engrosamientos septales de aspecto congestivo. Esqueleto torácico sin lesiones traumáticas ni infiltrativas evidentes. Esófago con sonda en su interior con extremo en cámara gástrica .

Impresión diagnóstica:
Tromboembolismo pulmonar subsegmentario en los territorios descritos. Focos de condensación atelectásicos bibasales. Signos de congestión pulmonar.